TC de tórax

Hallazgos:
Árbol traqueobronquial principal permeable. No se observan focos de condensación. Pequeños nódulos pulmonares no mayores de 5 mm. Foco de vidrio esmerilado periférico inespecífico en el lóbulo inferior derecho. Superficies pleurales y pericardio sin alteraciones. Corazón de tamaño normal. Grandes vasos mediastínicos de trayecto y calibre normales. Linfonodos aumentados de tamaño en grupos prevascular, subaórtico, hiliar, paratraqueal derecho y subcarinal, destacando en estos 2 últimos adenopatía de hasta 12 y 20 mm en su diámetro menor. Esqueleto torácico sin lesiones de aspecto agresivo.

Impresión:
Adenopatías mediastínicas conocidas, las mayores de ubicación subcarinal y paratraqueal derecha con disminución de tamaño con respecto a control previo. Podría corresponder a una sarcoidosis inducida por fármacos (etanercept)